HALLAZGOS: Árbol traqueo-bronquial principal permeable. Los múltiples nódulos sólidos bilaterales de distribución azarosa persisten de similar tamaño y cantidad que en el estudio previo. El retículo y engrosamiento de los septos asociado a tenue vidrio esmerilado de predominio subpleural y posterior en segmentos superiores de lóbulos inferiores, que permanece similar. Se aprecian además algunos nódulos en relación a estos cambios, algo más abundantes, que también se mantienen estables. No han aparecido bronquiectasias ni panal. No se identifica condensación. No se aprecia derrame pleural ni pericárdico. Corazón de tamaño normal. Calcificaciones en vasos coronarios. Grandes vasos mediastínicos de calibre normal. Placas parietales mixtas en aorta, algunas del arco de superficie irregular. No se observan linfonodos mediastínicos aumentados de tamaño. Esqueleto torácico sin lesiones destructivas evidentes. Cifosis dorsal y espondilosis dorso-lumbar. Respecto a tomografía previa se ha hecho evidente el engrosamiento del plano dermo- epidermico en relación a la mama derecha asociado al aumento de atenuación del celular subcutáneo.
IMPRESIÓN: Nódulos pulmonares bilaterales estables. Retículo, engrosamiento de los septos y vidrio esmerilado periférico, sin cambios significativos. Existen algunas opacidades nodulares asociadas a estos cambios en LSD, lo que hace considerar controlar para descartar linfangitis carcinomatosa. Se ha hecho evidente el engrosamiento del plano dermo-epidérmico de la mama derecha. ¿inflamatorio - neoplásico? ¿Post radioterapia? Se sugiere evaluar dirigidamente.